TC de tórax

Hallazgos:
Árbol traqueo-bronquial principal permeable. Atelectasias en segmento posterior del lóbulo superior derecho, parcial del lóbulo medio y basal posterior del lóbulo inferior derecho. Atelectasias subsegmentarias en lóbulo inferior izquierdo y lingula. Nódulo pulmonar de 3 mm (imagen 106) en la língula, inespecífico. Superficies pleurales y pericardio sin alteraciones. Corazón de tamaño normal. Ateromatosis calcificada aortica y de arterias coronarias. Arteria pulmonar de calibre aumentado mide 34 mm. Resto de grandes vasos mediastínicos de trayecto y calibre normales. No se observan linfonodos mediastínicos mayores de 10 mm. Múltiples fracturas antiguas de arcos costales bilaterales. Aumento de la curvatura cifótica dorsal y deformidad de la caja torácica asociada a cambios degenerativos. Hernia hiatal por deslizamiento.

Impresión:
Atelectasias segmentarias y subsegmentarias bilaterales. Arteria pulmonar de calibre aumentado. Múltiples fracturas antiguas de arcos costales bilaterales. Aumento de la curvatura cifótica dorsal y deformidad de la caja torácica asociada a cambios degenerativos. Hernia hiatal. Ateromatosis aortocoronaria.